Descripción de hallazgos:
Masa sólida de bordes mal definidos con realce heterogéneo en esófago distal, de próximamente 43 x 31 x 70 mm que oblitera el lumen y provoca dilatación hacia proximal, con contenido de retención. Esta masa contacta la vena pulmonar inferior izquierda y el borde posterior de la aurícula izquierda, con un fino plano de clivaje adiposo entre estas estructuras. Envuelve la cara anterior de la aorta descendente en aproximadamente un 50% de la circunferencia, sin plano de clivaje con esta estructura, extendiéndose hacia el espacio retrocrural izquierdo y también al lóbulo inferior izquierdo. Focos de condensación en los segmentos basales del lóbulo inferior izquierdo, algunos de morfología nodular. Leve derrame pleural ipsilateral. Varias imágenes nodulares periféricas y subpleurales en el lóbulo superior izquierdo de hasta 14 mm. Adenopatías paratraqueales inferiores, infracarinales, paraesofágicas, paracardíacas bilaterales e hiliar izquierdas, las cuales presentan realce heterogéneo, la mayor de ellas infracarinal de 12 mm. Árbol traqueo-bronquial principal permeable. Pericardio sin alteraciones. Corazón de tamaño normal. Calcificaciones en arterias coronarias. Grandes vasos mediastínicos permeables. Calcificación en el plano valvular aórtico. No se observa lesiones óseas infiltrativas. Cambios degenerativos de la columna dorsal.

Impresión:
Masa esofágica de aspecto neoplásico, asociada a adenopatías mediastínicas. Focos de condensación pulmonares izquierdos,posiblemente invasión de lesión esofágica. Nódulos pulmonares subpleurales en el lóbulo superior izquierdo de naturaleza indeterminada. Ateromatosis aórtica. Derrame pleural leve izquierdo Ateromatosis aórtica.